Hallazgos: Tráquea y bronquios principales permeables. No se observa focos de condensación. Han aparecido pequeñas densidades centrolobulillares en el segmento anterior del lóbulo superior izquierdo. No hay cambios en los pequeños nódulos pulmonares sólidos de hasta 3 mm. No han aparecido nuevos nódulos pulmonares. Superficies pleurales sin alteraciones. Finas bandas atelectásicas bibasales. Corazón de tamaño normal. Leve derrame pericárdico sin cambios. Grandes vasos mediastínicos de trayecto y calibre normales. Se mantienen de similar tamaño las adenopatías subcarinales , retrotraqueal y paracardíacas derechas. Aumento de tamaño de la axilar derecha de 15 mm en el eje corto (previo 11 mm). No han aparecido otros linfonodos mayores de 10 mm. Esqueleto torácico sin lesiones destructivas ni infiltrativas evidentes. Cambios degenerativos en la columna dorsal. Reservorio de quimioterapia región pectoral izquierdo con catéter con extremo distal insinuado en vena cava superior, sin cambios. Tiroides aumentada de tamaño, pequeños nódulos hipodensos bilaterales, sin cambios.
Impresión diagnóstica: Pequeño foco de densidades centrolobulillares n el lóbulo superior izquierdo, posiblemente en contexto inflamatorio infeccioso. Aumento de tamaño de la adenopatía axilar derecha, el resto de las adenopatías sin cambios significativos. Leve derrame pericárdico sin cambios. Pequeños nódulos pulmonares bilaterales, inespecíficos, sin cambios. Bocio y nódulos tiroideos, sin cambios.